Informe de TC de tórax

Hallazgos:
Tráquea y bronquios principales de trayecto y calibre conservados, permeables. El tronco de la arteria pulmonar se observa aumentado de calibre llegando a medir aproximadamente 32 mm. No se observan defectos de llene sugerentes de trombos en tronco ni ramas segmentarias. Engrosamiento parietal de la rama interlobar derecha sugerente de secuelas de TEP antiguo. En el parénquima pulmonar sin focos de condensación, observándose algunas áreas de opacidad en vidrio esmerilado y opacidad en mosaico. Atelectasia parcial de la língula. No se observa derrame pleural ni neumotórax. Aorta de calibre normal, con engrosamiento parietal por compromiso ateromatoso, con troncos supraaórticos permeables. Arterias bronquiales finas. No se observan linfonodos mediastínicos mayores a 10 mm. Corazón se observa aumentado de tamaño a expensas de cavidades derechas. No se observa derrame pericárdico. En cortes abdominales se ve imagen expansiva del riñón izquierdo que podría corresponder a quiste parapielico, se sugiere complementar con ecografía abdominal. Acuñamiento de T4.

Impresión diagnóstica:
Examen sin evidencias de tromboembolismo pulmonar actual hasta ramas segmentarias. Secuelas de TEP interlobar derecho. Signos de hipertensión pulmonar. Fractura flexocompresiva de T4.